Hallazgos:
Arbol traqueobronquial principal permeable. Evaluación del parénquima pulmonar limitada por artefacto de movimiento respiratorio abundante. Opacidad pulmonar periférica asociada a disminución importante de volumen. Dilataciones bronquiales y enfisema paracicatricial de segmento apical del lóbulo superior derecho. En segmento anterior del lóbulo superior derecho se encuentra un nódulo no calcificado, relativamente plano, de 7mm. de diámetro mayor. Fenómenos atelectásicos pasivos en segmentos basales del lóbulo inferior izquierdo. Leve derrame pleural izquierdo. La aorta torácica es de calibre normal, presenta placas calcificadas en el arco y la porción descendente, abundantes ateromas calcificados de arterias coronarias. Corazón de tamaño normal, extenso reflujo del medio de contraste hacia vena cava inferior indicativo de insuficiencia tricuspídea.

Impresión diagnóstica:
Nódulo pulmonar en lóbulo superior derecho, de aspecto indeterminado. Fenómenos atelectásicos bibasales, leve derrame pleural izquierdo. Insuficiencia tricuspídea. Ateromatosis aorto-coronaria.